HALLAZGOS: Árbol tráqueo-bronquial principal permeable. Cambios post quirúrgicos en los lóbulos superior derecho y medio. No se observa formaciones nodulares en relación a las suturas. Persiste sin variaciones el pequeño nódulo del segmento basal lateral del lóbulo inferior izquierdo de 3 mm. No han aparecido nuevos nódulos. Mínimo enfisema paraseptal. Superficies pleurales y pericárdica sin alteraciones. Corazón de tamaño normal. Grandes vasos mediastínicos de calibre y trayecto normales. Algunas placas de ateroma parcialmente calcificadas en el arco aórtico, aorta descendente y troncos supraaórticos. No se observa linfonodos mediastínicos ni hiliares aumentados de tamaño. Esqueleto óseo sin lesiones destructivas o infiltrativas evidentes. Reservorio de quimioterapia pectoral izquierdo, con catéter cuyo extremo distal se ubica en la vena cava superior. Disminución de calibre del tronco venoso braquiocefálico izquierdo, sin variaciones, con aspecto de trombosis venosa crónica. Filtro de vena cava inferior.
IMPRESIÓN DIAGNÓSTICA: Pequeño nódulo pulmonar basal izquierdo sin variaciones. Cambios postquirúrgicos en el pulmón derecho. Ateromatosis aórtica y de troncos supraaórticos.